TC de tórax

Hallazgos:
Estructura ósea conservada. Se observa incurvación del séptimo, octavo y noveno cartílagos oral y costo condrales a izquierda, un nuevo lo que determina prominencia a hacía anterior en el hipocondrio izquierdo. No se observa alteración esternal significativa. Escoliosis dorsal de convexidad derecha, con moderada rotación de cuerpos vertebrales. Corazón y vasos mediastino de calibre y trayecto normal. Tráquea y bronquios principales permeables, pulmones bien insuflados, sin imágenes de consolidación ni nódulos.

Impresión:
Escoliosis dorsal, incurvación de cartílagos costo condrales bajos a izquierda